TC de tórax

Hallazgos:
Árbol tráqueo-bronquial principal permeable. Grandes vasos mediastínicos de trayecto y calibre normal. Pulmón derecho bien insuflado. Pulmón izquierdo reexpandido con leve neumotórax residual. Bulas en ambas ápices de hasta 28 mm. Tubo de drenaje pleural izquierdo. No se observa derrame pleural. No se observa linfonodos mediastínicos aumentados de tamaño. Corazón de tamaño normal. Leve a moderado enfisema de partes blandas de pared torácica izquierda.

Impresión:
Control de neumotórax izquierdo con tubo de drenaje pleural y reexpansión pulmonar en evolución. Bulas apicales bilaterales.